TC de tórax
Hallazgos: Árbol traqueo-bronquial principal permeable. En comparación con estudio previo han aumentado en número y tamaño los nódulos pulmonares bilaterales, de distribución periférica, la gran mayoría marginado por un halo de vidrio esmerilado, en contacto con estructuras vasculares, de predominio a izquierda y hacia el LII, a excepción de un pequeño nódulo del segmento apicoposterior del lóbulo superior izquierdo (111), que disminuyó. Se ha constituido foco de condensación en los segmentos basales posterior y lateral del LII, marginado por opacidades en vidrio esmerilado. Leve disminución de tamaño del foco de condensación del segmento basal medial del LID. Pequeños quiste pulmonares sin cambios. No se observa derrame pleural ni pericárdico. Corazón de tamaño normal. Grandes vasos mediastínicos de trayecto y calibre normales. Ateromatosis aórtica. Se ha retirado catéter venoso central derecho. Se ha instalado catéter venoso central periférico izquierdo, con extremo distal en No se observa linfonodos mediastínicos aumentados de tamaño. Leve disminución de altura con esclerosis de la plataforma superior del cuerpo vertebral T4, que no estaba presente exámenes de mayo de 2020. Nódulo tiroideo derecho hipodenso, sin cambios significativos. Imagen focal hipodensa en el segmento hepático III de 13 mm, de aspecto quístico.
Impresión: Aparición de foco de condensación en el LII y aumento en número y tamaño de los nódulos pulmonares bilaterales, compatibles con infección fúngica angioinvasiva en evolución. Incipiente fractura por insuficiencia vertebral dorsal superior. Resto del estudio sin cambios significativos.